INFORME DE TC DE TÓRAX

DESCRIPCIÓN DE HALLAZGOS:
Árbol traqueobronquial principal permeable. Traqueocele posterior derecho polilobulado de 15 x 7 mm. No se observan imágenes de condensación ni nódulos sospechosos. Tenues focos de opacidad en vidrio esmerilado bilaterales, algunas de morfología redondeada (p.ej. en lóbulo superior derecho imagen 124, 132) y otras más periféricas (p.ej. en lóbulo inferior derecho imagen 115, en lóbulo inferior izquierdo imágenes 183 y 241). Nódulo de 7 mm en relación a la cisura mayor derecha, de morfología poligonal, probablemente linfonodo intrapulmonar. Superficies pleurales sin alteraciones. No se observa derrame pleural. Corazón de tamaño normal. No se identifica derrame pericárdico. Grandes vasos mediastínicos de calibre y trayecto normales. No se observan linfonodos mediastínicos ni hiliares aumentados de tamaño. Esqueleto torácico sin lesiones de aspecto agresivo.

IMPRESIÓN DIAGNÓSTICA:
Tenues opacidades en vidrio esmerilado bilaterales de aspecto inflamatorio - Infeccioso. En contexto epidemiológico actual considerar dentro de los diagnósticos diferenciales neumonía covid 19.